Informe de TC de tórax

Hallazgos:
Tráquea y bronquios principales permeables. Bandas pleurparenquimatosas y pequeños nódulos calcificados en el lóbulo superior derecho, que determinan disminución de volumen y bronquiectasias por tracción. Enfisema paraseptal sustancial, la bula mayor mide 62 mm de diámetro. Opacidades reticulares y en vidrio esmerilado subpleurales en los lóbulos inferiores y en la língula, asociadas a algunas bronquiolectasias por tracción, sin panalización No se observa focos de condensación ni nódulos sospechosos. Pequeños nódulos calcificados bilaterales benignos. No se observa derrame pleural ni neumotórax. Corazón de tamaño normal. No se observa derrame pericárdico. Grandes vasos mediastínicos de trayecto y calibre conservados. El tronco de la arteria pulmonar mide 23 mm. Adenopatías mediastínicas en los grupos prevascular izquierdo, subcarinal y paratraqueales inferiores de hasta 12 mm. También se observa pequeños linfonodos hiliares y algunas adenopatías axilares bilaterales de hasta 14 mm. Linfonodos calcificados paratraqueales derechos, improntan el cayado de la vena ácigos. Tornillo de osteosíntesis en escápula izquierda. No se observan lesiones óseas de aspecto agresivo. Leve dilatación esofágica.

Impresión:
Signos de enfermedad pulmonar difusa con elementos de fibrosis, con patrón de probable neumonía intersticial usual (UIP). Enfisema pulmonar extenso. Atelectasia cicatricial parcial del lóbulo superior derecho. Adenopatías mediastínicas y axilares bilaterales. Leve dilatación esofágica.